TOMOGRAFÍA COMPUTADA DE TÓRAX

DESCRIPCIÓN DE HALLAZGOS:
Examen limitado por artefacto de movimiento respiratorio. Árbol traqueo-bronquial principal permeable, con leve engrosamiento bronquial difuso. Ascenso del hemidiafragma derecho. Pulmones hipoinsuflados, con bandas atelectásicas bibasales. Tenues opacidades en vidrio esmerilado difuso que pueden estar en contexto de hipoinsuflación. No se observa imágenes de condensación ni nódulos pulmonares mayores de 4 mm. Leve derrame pleural izquierdo. Pericardio sin alteraciones. Corazón de tamaño normal. Calcificaciones coronarias. Grandes vasos mediastínicos de trayecto y calibre normales. Placas calcificadas en arco y porción descendente de la aorta y en los orígenes de la subclavia izquierda y del tronco arterial braquicefálico. Linfonodos mediastínicos de hasta 8 mm en espacio prevascular y paracardíacos derechos. Esqueleto torácico sin lesiones infiltrativas evidentes, con cambios degenerativos en columna dorsal. Leve acuñamiento anterior de los cuerpos vertebrales T11 y T12. Tiroides pequeña, con un nódulo parcialmente calcificado en el polo inferior del lóbulo derecho.

IMPRESIÓN:
Derrame pleural izquierdo leve. Ateromatosis aórtica, coronaria y de vasos supra-aórticos. Adenopatías mediastínicas.